Informe de TC de tórax
Descripción de hallazgos: Vía aérea principal permeable. No se observa focos de condensación ni nódulos pulmonares. Bandas atelectásicas basales izquierdas. No se identifica derrame pleural. Reservorio de quimioterapia en pared torácica anterior derecha, con extremo de catéter en vena cava superior. Grandes vasos mediastínicos permeables. Corazón de tamaño normal, no se observa derrame pericárdico. No se identificaron adenopatías mediastínicas. Adenopatía de 6 mm en cadena mamaria interna derecha, no presente en examen previo. Lesión osteolítica de aspecto no agresivo del cuarto cuerpo vertebral dorsal.
Impresión diagnóstica: Pequeña adenopatía en cadena mamaria interna derecha, inespecífica.